Tomografía computada de tórax
Hallazgos: Tubo traqueal bien posicionado. Sonda gástrica en lumen esofágico. El árbol tráqueo bronquial principal se observa permeable. Focos de condensación subsegmentarios en segmentos posteriores de lóbulos superiores e inferiores a ambos lados. Corazón de tamaño normal. No observo derrame pericárdico ni derrame pleural. No se identifica neumotórax. No se observan linfonodos mediastínicos aumentados de tamaño.
Impresión: Focos de condensación pulmonar subsegmentarios de probable origen aspirativo.